Tomografía computada de tórax

Hallazgos:
Artefacto de movimiento respiratorio, que limita la evaluación. Tráquea y bronquios principales permeables. Secreciones bronquiales en lóbulo inferior derecho. Leve dilatación bronquial cilíndrica de los lóbulos inferiores, medio y língula. Retículo subpleural bibasal escaso, de predominio izquierdo, sin bronquiectasias por tracción ni panal. Pequeños nódulos calcificados pulmonares bilaterales, benignos. Leve enfisema pulmonar paraseptal y centrolobulillar. No se observan focos de condensación. Superficies pleurales sin alteraciones. Corazón de tamaño normal, presenta adelgazamiento e hipodensidad subendocárdica de la pared lateral del tercio apical. Calcificaciones coronarias. Pericardio fino. Grandes vasos mediastínicos de trayecto y calibre normal. Ateromatosis aórtica con extensión a vasos supraaórticos. No se observan linfonodos aumentados de tamaño. Esqueleto tóracico sin lesiones traumáticas ni destructivas. Tiroides levemente aumentada de tamaño. Pequeña hernia hiatal por deslizamiento.

Impresión:
Bronquiectasias bilaterales. Enfisema pulmonar. Signos de enfermedad pulmonar intersticial, con patrón indeterminado para neumonía intersticial usual. Secuela de infarto de pared lateral del VI. Ateromatosis aortocoronaria. Bocio difuso. Pequeña hernia hiatal.